Tomografía computada de tórax
Antecedentes clínicos: Estenosis aórtica severa, estudio preoperatorio.
Hallazgos: Vía aérea principal permeable. Bronquiectasias cilíndricas y bandas parenquimatosas retráctiles en el segmento posterior del lóbulo superior derecho. No se observa condensaciones ni nódulos de aspecto sospechoso. Mínimo enfisema pulmonar paraseptal. No se observa derrame pleural. Dilatación de la aorta ascendente, mide 46 mm. Placas de ateroma calcificadas parietales aórticas y en el origen de arteria subclavia derecha, algunas de estas placas cálcicas comprometen la aorta ascendente distal, no hay placas cálcicas significativas en la raíz aórtica ni en la aorta ascendente proximal. Corazón de tamaño conservado, no se observa derrame pericárdico. Extensas calcificaciones en el plano valvular aórtico y algunas calcificaciones en las arterias coronarias. El score de calcio de la válvula aórtica es de 3.807,5 UA. No se observa adenopatías mediastínicas, hay algunos linfonodos calcificados mediastínicos e hiliares. Esqueleto torácico sin lesiones infiltrativas.
Impresión: Signos de valvulopatía aórtica. Dilatación de aorta ascendente. Ateromatosis aortocoronaria. Atelectasia cicatricial parcial del lóbulo superior derecho. Leve enfisema pulmonar.